Hallazgos: Árbol traqueo-bronquial principal permeable. Pulmones adecuadamente insuflados. Pequeñas opacidades en vidrio esmerilado asociado a pequeños neumatoceles de hasta 6 mm en el segmento basal medial del lóbulo inferior derecho, sugerentes de contusión pulmonar. No se observan otras opacidades pulmonares ni condensaciones, así como tampoco nódulos pulmonares mayores 5 mm de diámetro. No se observa derrame pleural. Pericardio sin alteraciones. Corazón de tamaño normal. Grandes vasos mediastínicos de trayecto y calibre normales. No se observan linfonodos mediastínicos aumentados de tamaño. Esqueleto torácico sin lesiones traumáticas ni destructivas.
Impresión diagnóstica: Pequeño foco de vidrio esmerilado asociado pequeño neumatocele en el lóbulo inferior derecho sugerente de contusión pulmonar.